HALLAZGOS:
Examen técnicamente adecuado, con correcta opacificación de la arteria pulmonar y sus ramas. No se observan defectos de llenado en el árbol arterial pulmonar compatibles con trombos. Tronco de la arteria pulmonar de 21 mm de diámetro. Cámaras cardiacas de tamaño conservado, con relación VD/VI < 1. No se observa engrosamiento ni derrame pericárdico. Grandes vasos mediastínicos sin alteraciones. Como variante se observa nacimiento de arteria carotídea izquierda a partir del tronco braquiocefálico. No se observan adenopatías hiliares ni mediastínicas. No se observa engrosamiento ni derrame pleural. Tampoco signos de neumotórax. Árbol traqueo-bronquial principal permeable. Atelectasias subsegmentarias en ambos lóbulos inferiores y en língula. No se identifican focos de condensación ni nódulos mayores de 5 mm. Esqueleto torácico sin lesiones traumáticas ni infiltrativas evidentes.

IMPRESIÓN:
Examen sin evidencia de tromboembolismo pulmonar.